TC DE TÓRAX
DESCRIPCIÓN DE HALLAZGOS: Árbol traqueobronquial principal permeable. Banda atelectásica segmentaria basal posterior izquierda y subsegmentarias en língula. Ascenso del hemidiafragma izquierdo. No se identifican lesiones nodulares pulmonares sospechosas ni focos de condensación. No se observa derrame pleural. Pericardio fino. Corazón de tamaño conservado. Grandes vasos mediastínicos de calibre normal. Aorta torácica y troncos vasculares supraaórticos con placas de ateroma calcificadas. Imagen sugerente de trombo parcial en vena yugular derecha. No se identifican adenopatías en mediastino. Pequeños linfonodos paracardíacos de hasta 3 mm. No se observan lesiones óseas destructivas evidentes en esqueleto torácico.
IMPRESIÓN DIAGNÓSTICA: Sospecha de Ca de vesícula en etapificación, sin evidencias de diseminación al tórax. Ateromatosis aórtica y de vasos supraaórticos. Trombo parcial en vena yugular derecha.